Tomografía computada de tórax
Descripción de hallazgos: Vía aérea principal permeable. La mayoría de los nódulos pulmonares han aumentado de tamaño, a modo de ejemplo el nódulo del segmento basal anterior del lóbulo inferior derecho que previamente medía 16 mm, actualmente mide 22 mm y presenta bordes espiculados. Además han aparecido varios nódulos pulmonares, todos menores de 10 mm. No se observa derrame pleural ni neumotórax. Grandes vasos mediastínicos de trayecto y calibre normales. Corazón de tamaño normal. No se observan linfonodos mediastínicos ni hiliares mayores de 10 mm. Reservorio de quimioterapia en pared torácica anterior izquierda, con catéter con extremo en vena cava superior. Nódulo tiroideo istmico calcificado de 7 mm, sin variaciones significativas. Ha aparecido un nódulo sólido de aproximadamente 18 mm en relación a la cadena mamaria interna derecha
Impresión: Nódulos pulmonares bilaterales, compatible con implantes secundarios, de mayor numero y tamaño que en examen previo. Nódulo sólido en relación a la cadena mamaria interna derecha. Nódulo tiroideo istmico sin variaciones.